Tomografía computada de tórax

Hallazgos:
Se ha instalado catéter que ingresa por vía pectoral derecha a arteria subclavia, con extremo en el arco aórtico. Suturas pericatéter en la región pectoral. Leve cantidad de líquido denso periaórtico proximal, pericárdico y mediastínico. En la región infraclavicular derecha, adyacente al catéter, ha aparecido una colección densa con burbujas en su interior, que mide 52 x 50 x 57 mm. Se asocia aumento de volumen y densidad del plano subcutáneo y muscular pectoral. Aorta torácica de calibre y trayecto conservados en todos sus segmentos. Algunas placas de ateroma calcificadas en aorta ascendente, arco y aorta descendente. Tronco de la arteria pulmonar de 20 mm de diámetro. Corazón de tamaño normal. Linfonodos mediastínicos de tamaño normal. Ha aumentado el derrame pleural, siendo de forma bilateral, de leve cuantía. Tubo endotraqueal, con extremo a 40 mm de la carina. Árbol traqueo-bronquial principal permeable. Pulmones hipoinsuflados. No se observan imágenes categóricas de condensación. Han aparecido atelectasia completa del lóbulo inferior izquierdo y de los segmentos posteriores del lóbulo inferior derecho. Esqueleto torácico sin lesiones. Sonda enteral, con extremo en esófago distal. Se han instalado catéteres en vena cava inferior y yugular derecho, con extremos en vena cava superior.

Impresión:
Hematoma infraclavicular derecho, asociado a catéter que ingresa por vía pectoral. Hemopericardio, de leve cuantía. Líquido hemático periaórtico. Derrame pleural leve bilateral. Atelectasia del lóbulo inferior izquierdo y segmentos posteriores del lóbulo inferior derecho.